Informe de TC de tórax
Hallazgos: Árbol tráqueo-bronquial principal permeable. Engrosamiento peribroncovascular y de septos interlobulillares, asociado a extensas opacidades bilaterales con atenuación en vidrio esmerilado de distribución difusa. Foco de condensación en segmento lingular y lóbulos inferiores. Moderado derrame pleural derecho y leve a izquierda con atelectasia de segmentos adyacentes. Aorta de calibre normal con placas parietales. Ateromatosis de arterias coronarias. Tronco de la arteria pulmonar de calibre aumentado, mide 33 mm. Extensas calcificaciones en el plano válvulas aórtico y mitral. Aumento del tamaño de todas las cavidades cardiacas. Linfonodos mediastínicos aumentados de tamaño en ubicación paratraqueal superior e inferior derecha e inferior izquierda, prevasculares e hiliares izquierdos. Cambios degenerativos y aumento de la cifosis en columna dorsal.
Impresión: Signos de edema pulmonar. Focos de condensación en segmento lingular y lóbulos inferiores, compatible con cuadro infeccioso. Tronco de la arteria pulmonar de calibre aumentado lo que puede estar en el contexto de hipertensión pulmonar.. Moderado derrame pleural derecho y leve a izquierda Cardiomegalia global. Ateromatosis aórtica y de arterias coronarias Signos de valvulopatía mitral y aórtica.